Tomografía computada de tórax
Descripción de hallazgos: Se logra adecuado contraste a nivel de arteria pulmonar y ramas segmentarias. No se observan defectos de llene sugerentes de trombos. Arteria pulmonar a nivel de la bifurcación de calibre normal, mide 21 mm. Cámaras cardiacas de tamaño normal, con relación VD/VI menor a 1. Árbol tráqueo-bronquial principal permeable. Grandes vasos mediastínicos de trayecto y calibre normal. Pulmones sin imágenes de condensación ni nódulos mayores a 4 mm. Fina banda atelectásica basal derecha. No se observa derrame pleural. No se observa linfonodos mediastínicos aumentados de tamaño. Esqueleto óseo sin lesiones de aspecto agresivas.
Impresión: Examen negativo para tromboembolismo pulmonar.